TOMOGRAFÍA COMPUTADA DE TÓRAX
ANTECEDENTES: No referidos.
HALLAZGOS: Vía aérea central principal permeable. No se identifican focos de condensación ni nódulos pulmonares sospechosos mayores de 4 mm. Pequeño nódulo de 3 mm en lóbulo superior izquierdo, inespecífico. Grandes vasos mediastínicos de calibre y trayecto conservado. Tronco de la arteria pulmonar de 22 mm. Arteria bronquial que nace desde el arco aórtico levemente dilatada, mide 3 mm. Incidentalmente se identifica un defecto de llene central en la rama de la arteria pulmonar para segmento basal lateral del lóbulo inferior derecho. Pericardio fino, sin derrame. No se observa derrame pleural. Corazón de tamaño normal, con adecuada relación a las cámaras ventriculares. Linfonodos mediastínicos de tamaño conservado. Esqueleto torácico sin lesiones agresivas evidentes.
IMPRESIÓN: Tromboembolismo pulmonar segmentario en lóbulo inferior derecho, de aspecto reciente y sin signos tomográficos de sobrecarga ventricular derecha.